Hallazgos:
Tráquea y bronquios principales permeables. Traqueoceles en el aspecto posterolateral derecho de la tráquea. No se observan focos de condensación. Las imágenes pseudonodulares de 4 mm del segmento basal posterior del lóbulo inferior derecho (202) y del segmento basal lateral del lóbulo inferior izquierdo (175) persisten sin cambios significativos. También los nódulos de 4 mm en los segmentos basales lateral y anteromedial del lóbulo inferior izquierdo no muestran cambios de tamaño (imágenes 233 y 224). No se han agregado nuevos nódulos pulmonares. Superficies pleurales y pericardio sin alteraciones. Corazón de tamaño normal. Grandes vasos mediastínicos permeables y de calibre normal. Catéter venoso de quimioterapia yugular derecho con extremo distal en vena cava superior. No se han agregado adenopatías mediastínicas ni axilares. Esqueleto torácico sin lesiones destructivas evidentes. Imagen esclerótica en cuerpo vertebral dorsal con el aspecto de un foco de enostosis. Prótesis mamarias bilaterales.

Impresión:
Pequeños nódulos pulmonares, estables.